TC DE TÓRAX

HALLAZGOS:
Árbol traqueo-bronquial principal permeable. Pulmones adecuadamente insuflados, sin imágenes de condensación ni nódulos. Banda atelectásicas subsegmentarias posterior inferior derecha. Superficies pleurales y pericardio sin alteraciones. Corazón de tamaño normal. Grandes vasos mediastínicos de trayecto y calibre normales. Se observa además circulación colateral arterio-venosa en el mediastino adyacente a las arterias aorta y pulmonar,. Además en las regiones pectoral y cervical izquierda. No se observan linfonodos mediastínicos aumentados de tamaño. Esqueleto torácico sin lesiones traumáticas ni infiltrativas evidentes. Marcapasos en región pectoral izquierda, con electrodos continuos. Incidentalmente se observa en el segmento IVa hepático un área hipervascular, que retrae la capsula hepática y es vascularizada por vasos hepáticos y extra-hepáticos.

IMPRESIÓN:
Extensa circulación colateral arterio venosa de mediastino, pectoral y cervical izquierdos, de causa no precisada en este estudio. Area hipervascular hepática, de naturaleza indeterminada.